TC de tórax

Antecedentes:
Neumonía a repetición.

Descripción de hallazgos:
Tráquea y bronquios de calibre normal, permeables. Leve engrosamiento parietal bronquial difuso. Bronquiectasias quísticas en los segmentos posterior y apical del lóbulo superior derecho, cilíndricas y varicosas en segmento medial del lóbulo medio, segmentos superior y basal posterior del lóbulo inferior izquierdo, así como en segmento lingular inferior. Estas bronquiectasias se asocian a atelectasia de dichos segmentos. Mosaico de perfusión difuso pulmonar bilateral determinado por fenómenos de atrapamiento aéreo. No se identifica áreas de condensación ni nódulos sospechosos. Espacios pleurales sin evidencias de derrame. Corazón de tamaño normal. No se observa derrame pericárdico. Arteria pulmonar de calibre normal. Aorta de calibre normal. Calcificaciones en arterias coronarias. Leve dilatación de arterias bronquiales. No se identifica adenopatías mediastínicas ni axilares. No se observa lesiones óseas de carácter destructivo. Nódulos tiroideos hipodensos de hasta 9 mm bilaterales. Muy pequeña hernia hiatal por deslizamiento.

Impresión diagnóstica:
Bronquiectasias bilaterales y signos de bronquiolitis constrictiva. Ateromatosis aórtica y coronaria. Nódulos tiroideos. Pequeña hernia hiatal.